TC de tórax

Antecedentes clínicos:
Inmunodeficiencia. Poliadenopatías en estudio.

Hallazgos:
Tráquea y bronquios permeables. No se observan focos de condensación o nódulos mayores de 3 mm. No se observa derrame pleural. Aorta torácica y arteria pulmonar de calibre conservado. Corazón de tamaño normal. No se observan adenopatías hiliares o mediastínicas. Linfonodos cervicales inferiores y tamaño normal. Ganglios axilares aumentados de tamaño, hasta 15 mm en el eje mayor, bien delimitados y homogéneos. Estructura ósea sin lesiones destructivas o infiltrativas.

Impresión:
Adenopatías axilares bilaterales.